Informe de TC de tórax
Hallazgos: Tráquea y bronquios principales permeables. Leve enfisema pulmonar de distribución preferente paraseptal y predominio en lóbulos superiores. Se observa nódulos pulmonares sólidos, no calcificados, en ambos campos, observando dos de 4 mm cada uno, en el lóbulo superior derecho; dos de 3 y 4 mm. en el lóbulo inferior derecho; y por lo menos tres de 5,4 y 3 mm en el lóbulo inferior izquierdo. Engrosamiento difuso de las paredes bronquiales y algunas imágenes de impactación mucosa bronquial en lóbulos inferiores. Aorta y troncos supraaórticos de calibres normales y permeables. Placas ateromatosas mixtas en la aorta descendente. Corazón de tamaño normal. No hay derrame pericárdico. Arteria pulmonar de calibre normal. En los cortes abdominales se advierte pequeñas lesiones focales hepáticas que pueden corresponder a quistes, eventualmente caracterizar con TAC de Abdomen.
Impresión: Enfisema pulmonar, múltiples nódulos pulmonares de aspecto indeterminado. Ateromatosis aórtica.